TC de tórax

Hallazgos:
Examen técnicamente adecuado, con buena opacificación de la arteria pulmonar y sus ramas. No se observan defectos de llene endovasculares en el árbol arterial pulmonar compatibles con trombos. Tronco de la arteria pulmonar de 26 mm de diámetro. Relación VD/VI menor a 1. Ambos valores en rango normal. Grandes vasos mediastínicos sin alteraciones. Linfonodos mediastínicos de tamaño normal. Corazón de tamaño normal. Árbol traqueo-bronquial principal permeable. Pulmones adecuadamente insuflados. Foco de condensación en segmento superior de lóbulo inferior derecho. Moderado derrame pleural derecho.

Impresión:
Examen sin evidencias de tromboembolismo pulmonar. Moderado derrame pleural derecho asociado a foco de condensación basal ipsilateral.